Descripción de hallazgos: Árbol traqueo - bronquial permeable. No se observan imágenes de condensación. Múltiples nódulos sólidos menores de 5 mm, de distintos tamaños en ambos campos pulmonares, de distribución aleatoria. Espacios pleurales y pericardio sin alteraciones. Corazón de tamaño normal. Relación VD/VI menor a 1. Se observa defecto de llene y dilatación ea nivel de la arteria segmentaria basal anterior del lóbulo inferior derecho y de ramas segmentarias del lóbulo superior izquierdo y basales anteromedial y lateral del lóbulo inferior izquierdo. Resto de grandes vasos mediastínicos de trayecto y calibre normal. Tronco de arteria pulmonar mide 23 mm. No se observa linfonodos mediastínicos aumentados de tamaño. Pequeño nódulo hipodenso en lóbulo tiroideo derecho.
Impresión diagnóstica: Tromboembolismo pulmonar bilateral segmentario de aspecto agudo, sin signos de sobrecarga ventricular derecha. Múltiples nódulos pulmonares sugerentes de implantes secundarios. Nódulo tiroideo derecho. Nota: Se entrega informe al paciente y se indica acudir a servicio de urgencia.